TOMOGRAFÍA COMPUTADA DE TÓRAX
DESCRIPCIÓN DE HALLAZGOS: Examen espirado, con artefactos de movimiento. Se obtiene buena opacificación de la arteria pulmonar y sus ramas. No se observan defectos de llene en el árbol arterial pulmonar compatibles con trombos. Tronco de la arteria pulmonar de 27 mm de diámetro. Relación VD/VI < 1. Ambos valores en rango normal. Ateromatosis cálcica aórtica, de troncos arteriales supraaórticos y arterias coronarias. Corazón de tamaño normal. No se observa derrame pericárdico. Linfonodos paratraqueales de hasta 10 mm. Nódulo hiliar derecho de 20 mm, que impresiona corresponder a adenopatía. Derrame pleural laminar bilateral. Árbol traqueo-bronquial principal permeable. Pulmones hipoinsuflados, sin imágenes de condensación. Se observan áreas en vidrio esmerilado, posiblemente por hipoinsuflación. Zonas de leve retículo intralobulillar periférico. No se observa panalización. Bandas atelectásicas bilaterales y gruesa atelectasica en el segmento posterior del LSD. Fractura consolidada del séptimo arco costal derecho.
IMPRESIÓN: Examen negativo para tromboembolismo pulmonar. Bandas atelectásicas bilaterales mayor en el LSD que pueden estar en el contexto de cambios obstructivos de la vía aérea. Opacidades en vidrio esmerilado que deben corresponder a una enfermedad intersticial, sin embargo se confunden con alteraciones de propias de la hipoinsuflación. Nódulo hiliar derecho, que impresiona corresponder a adenopatía. Ateromatosis cálcica aórtica, de troncos supraaórticos y coronaria.